Informe de TC de tórax
Hallazgos: Arbol traqueo bronquial principal permeable. En parénquima pulmonar se ve un nódulo de 3 mm en el segmento anterior del lóbulo superior izquierdo. No se ve signos de enfermedad intersticial ni áreas de condensación. Corazón y grandes vasos mediastínicos de calibre y trayecto normal. No hay adenopatías mediastínicas. No se ve derrame pleural ni neumotórax. No observo alteraciones pericárdicas. Los cortes que incluyen abdomen muestran una imagen exofítica del lóbulo derecho del hígado, mide 4.6 cm.
Impresión diagnóstica: Diminuto nódulo pulmonar, de aspecto más probablemente benigno. Imagen sugerente de una lesión focal hepática, se sugiere estudio dirigido.